Informe de TC de tórax

Hallazgos:
Examen técnicamente adecuado, con buena opacificación de la arteria aorta. Porción sinusal y aorta ascendente, de calibre y trayecto conservados. Arterias coronarias con tenues calcificaciones parietales. Flap de disección aórtico conocido que se extiende desde la aorta descendente hasta el segmento proximal de arteria iliaca común izquierda, con permeabilidad parcial del lumen falso, sin cambios significativos, con presencia de endoprótesis aórtica que se extiende desde 2 cm previos al origen del tronco común braquiocefálico derecho - carótida interna izquierda, esta última con un puente subclavio izquierdo permeable. La prótesis se extiende hasta el tercio medio de la aorta descendente, sin evidencias de fugas, ni roturas protésicas. Troncos supraaórticos permeables. Aorta descendente y aorta abdominal, permeables y de similar calibre, sin cambios respecto a estudio previo. Tronco celiaco, arterias mesentéricas superior e inferior y arterias renales permeables, todas se originan en el lumen verdadero. Arteria iliaca común derecha, sin flap de disección ni sitios de estenosis. Ateromatosis aortoilíaca calcificada, que no determina estenosis significativas. No se identifica formaciones aneurismáticas. Arteria pulmonar de calibre normal, sin defectos de llenes evidentes en estas fases. Superficies pleurales y pericardio sin alteraciones. Árbol traqueo-bronquial principal permeable. Pulmones adecuadamente insuflados, sin imágenes de condensación ni nódulos sospechosos mayores de 6 mm. Hígado de forma, tamaño y densidad normales, sin lesiones focales. Venas hepáticas, porta, esplénica y mesentéricas permeables. Vena cava, venas iliacas comunes, iliacas internas e iliacas externas permeables. Vía biliar fina. Vesícula moderadamente distendida, de pared fina. Páncreas, bazo, suprarrenales y riñones de tamaño normal. No se observa nefrolitiasis ni hidronefrosis. Quistes renales derechos sin cambios. Vejiga distendida, de pared fina, con contenido homogéneo. Próstata de tamaño normal. Estómago poco distendido. Intestino delgado y colon de calibre normal. No se observa líquido peritoneal ni linfonodos mayores de 10 mm.

Impresión:
Control de disección aórtica conocida, con endoprótesis aórtica, sin evidencias de complicaciones actuales. Resto del estudio sin cambios significativos.